TC de tórax
Descripción de hallazgos: Examen técnicamente adecuado, con buena opacificación de la arteria pulmonar y sus ramas. No se observan defectos de llene en el árbol arterial pulmonar compatibles con trombos. Tronco de la arteria pulmonar de 26 mm de diámetro. Cámaras cardiacas con relación VD/VI < 1. Grandes vasos mediastínicos sin alteraciones. No se observan linfonodos mediastínicos aumentados de tamaño. Superficies pleurales y pericardio sin alteraciones. Árbol traqueo-bronquial principal permeable. Algunas bronquiectasias en los lóbulos inferiores. Pulmones sin imágenes de condensación ni nódulos mayores de 4 mm. Cambios de aspecto fibrótico en ambos pulmones, con bulla subpleural apical derecha, blebs en ambos ápices pulmonares, y disminución de volumen con engrosamiento intersticial subpleural de los lóbulos inferiores. Megaesófago con contenido líquido. Lesión de aspecto no agresivo y matriz mixta del arco posterior de la décima costilla izquierda. ¿Fractura antigua?
Impresión diagnóstica: Examen sin evidencias de tromboembolismo pulmonar. Enfermedad pulmonar intersticial difusa con elementos de fibrosis, sin panalizacion, asociado a dilatacion esofagica. Considerar colagenopatia, dado antecedentes.